Informe de TC de tórax
Hallazgos: Artefacto por movimiento respiratorio, mayor en las bases. Adecuado contraste de arteria pulmonar y sus ramas, no se observan trombos. Tronco de la arteria pulmonar de calibre normal. Corazón con leve dilatación del VI. Ateromatosis coronaria extensa y cambios de cirugía de revascularización miocárdica. Aorta permeable, con calcificaciones parietales. Pequeña imagen de morfología ovalada adyacente a la arteria subclavia izquierda proximal, de densidad espontánea de 40 UH, posiblemente residual hemática. Leve derrame pericárdico y leve cantidad de líquido en mediastino anterior, no se observa colecciones ni neumomediastino. Leve derrame pleural bilateral, mayor a izquierda. Atelectasia parcial del lóbulo inferior izquierdo y atelectasias en banda en el lóbulo inferior derecho. Vía aérea principal permeable. No se observa condensaciones. Alambres esternotomía continuos, bien alineados, distancia máxima entre los segmentos esternales de 2 mm. Focos de enostosis costales derechos.
Impresión: Sin evidencias de tromboembolismo pulmonar. Leve derrame pleural bilateral, mayor a izquierda. Leve derrame pericárdico. Ateromatosis aortocoronaria. Cambios postquirúrgicos de revascularización miocárdica.